Informe de TC de tórax
Descripción de hallazgos: Vía aérea central permeable. Pulmones adecuadamente insuflados. No identifico focos de condensación ni nódulos sospechosos. Nódulo parcialmente calcificado y con contenido adiposo de 9 mm adyacente a cisura oblicua derecha , sin cambios respecto a estudio previo. Otros pequeñas imagenes poligonales menor a 3 mm pericisurales con aspecto de linfonodos. No identifico derrame pleural ni neumotórax. Corazón de tamaño normal, sin derrame pericárdico. Grandes vasos mediastínicos permeables, de calibre normal. No observo adenopatías mediastínicas ni axilares. Linfonodos calcificados hiliares derechos. Reservorio pectoral derecho con catéter con extremo distal en auricula derecha. No identifico lesiones óseas de aspecto agresivo.
Impresión diagnóstica: Sin evidencia de diseminación torácica. Nódulo sólido pericisural derecho con aspecto de hamartoma, sin cambios.